Hallazgos: Persiste el compromiso reticular y micronodular bilateral sin cambios significativos. La opacidad nodular de 8 mm. del segmento lingular ha disminuido de tamaño observándose actualmente solo una imagen de aspecto triangular de aproximadamente 4 mm. de diámetro de aspecto benigno. No han aparecido otros nódulos pulmonares. Linfonodos mediastínicos sin cambios. Ateromatosis cálcica aórtica. Cámaras cardíacas de tamaño normal. No se observa derrame pleural.
Impresión: Disminución de tamaño del nódulo lingular. Enfermedad intersticial retículo nodular sin cambios significativos.